TC DE TÓRAX

DESCRIPCIÓN DE HALLAZGOS:
Tráquea y bronquios fuentes permerables. Tubo traqueal a 12 mm de la carina. Condensación y atelectasia de los lóbulos inferiores y parte de los lóbulos superiores. Enfisema pulmonar paraseptal y centrolobulillar bilateral. Nódulo pulmonar sólido de 9 mm en lóbulo medio. Moderado derrame pleural bilateral. No se observa neumotórax. Grandes vasos mediastínicos de calibre conservado, con placas calcificadas de ateroma parietales aórticas. Corazón de tamaño conservado. Calcificaciones en arterias coronarias. Linfonodos mediastínicos menores de 10 mm. Leve aumento de densidad del tejido adiposo mediastínico superior izquierdo, de aspecto hemático. Catéteres venosos yugulares bilaterales con extremos insinuados en aurícula derecha. Sonda enteral con extremo infradiafragmático. Leve cantidad de líquido peritoneal perihepático y en gotera parieto cólica izquierda.

IMPRESIÓN:
Condensación y atelectasia en los lóbulos inferiores y parte de los lóbulos superiores. Moderado derrame pleural bilateral. Nódulo pulmonar derecho de naturaleza indeterminada. Enfisema pulmonar. Ateromatosis cálcica aórtica y de arterias coronarias. Ascitis leve.